TC de tórax

Hallazgos:
Se logra adecuado contraste a nivel de arteria pulmonar y ramas segmentarias. No se observan defectos de llene sugerentes de trombos. Arteria pulmonar a nivel de la bifurcación mide 32 mm Corazón aumentado de tamaño, con crecimiento biauricular. Relación VD/VI menor a 1. Árbol tráqueo-bronquial principal permeable. Ascenso gástrico. Grandes vasos mediastínicos de trayecto y calibre normal. Enfisema centrolobulillar derecho. En el segmento inferior de la língula, se observa bronquiectasias y signos de impactación mucosa. No se observa derrame pleural ni neumotórax. No se observa linfonodos mediastínicos aumentados de tamaño. En región paravertebral derecha, a nivel T10, se observa una lesión quística, ovalada, de bordes bien definidos, de 37 x 22mm, sin cambios significativos respecto a control previo.

Impresión:
Examen negativo para tromboembolismo pulmonar. Cambios postquirúrgicos de esofagectomía con ascenso gástrico retroesternal. Bronquiectasias lingulares Lesión quística paravetebral derecha, que podría corresponder a un linfocele, sin cambios respecto a control previo. Signos de hipertensión pulmonar. Cardiomegalia con crecimiento biauricular.